Tomografía computada de tórax

Hallazgos:
Vía aérea principal permeable. No se observa condensaciones ni nódulos pulmonares. Leve enfisema pulmonar paraseptal. Pequeña condensación en el segmento superior del lóbulo inferior izquierdo, adyacente a la pleura mediastínica, se asocia mínima dilatación bronquiolar y leve retracción de la cisura mayor, de menor tamaño. Grandes vasos mediastínicos permeables y de calibre normal. Corazón de tamaño normal, sin derrame pericárdico. No se observaron adenopatías ni derrame pleural. Catéter central izquierdo con extremo distal en la unión cavo atrial superior. Leve acuñamiento anterior de los cuerpos vertebrales T6 y T7, con esclerosis de las plataformas vertebrales, la de T7 no presente en examen previo. Fractura de quinto y sexto arcos costales anteriores izquierdos, adyacentes a la unión costocondral, no desplazadas y con signos de consolidación en evolución. En el plano dermo-epidérmico de la pared torácica anterior han aparecido varias colecciones líquidas con realce periférico, de hasta 10 mm de espesor, algunas se extienden al plano subcutáneo superficial. Leve engrosamiento del plano cutáneo de ambas axilas.

Impresión diagnóstica:
Colecciones líquidas dermo-epidérmicas de la pared torácica anterior. Enfisema pulmonar. Nuevo acuñamiento vertebral dorsal.